Hallazgos:
Traquea y bronquios permeables y de calibre normal. No se observan focos de condensación ni nódulos pulmonares. Superficies pleurales normales. Grandes vasos de configuración y calibre conservado. Corazón de tamaño normal. Linfonodos mediastínicos sin alteración.

Impresión:
Examen sin hallazgos sugerentes de neumonia.